Informe de TC de tórax
Hallazgos: Vía aérea principal permeable. No se observa focos de condensación. Disminución de volumen del pulmón izquierdo, con algunas bandas parenquimatosas densas periféricas de aspecto residual. No se observa nódulos mayores de 4 mm. No se observa derrame pleural. Mínimo engrosamiento pleural difuso izquierdo. Grandes vasos mediastínicos de calibre y trayecto normales. Corazón de tamaño conservado. Algunos linfonodos mediastínicos menores de 10 mm. Alambres de esternotomía continuos.
Impresión: Fenómenos atelectásicos pulmonares izquierdos y mínimo engrosamiento pleural difuso ipsilateral, posiblemente residuales.